Tomografía computada de tórax
Hallazgos: Vía aérea principal permeable. Pulmones adecuadamente insuflados. No se identifican focos de condensación. No se identifican nódulos pulmonares mayores de 4 mm. Leve enfisema centro acinar con predominio en lóbulos superiores. Tenues densidades en vidrio esmerilado de los segmentos basales en su aspecto posterior, que revierten en posición prono, hipoventilatorios. Grandes vasos mediastínicos de trayecto y calibre normales. Placa de ateroma en la pared aórtica con algunas calcificadas. Corazón de tamaño normal. No se observa derrame pleural. No se observa linfonodos mediastínicos aumentados de tamaño. Reservorio de quimioterapia en la pared anterior del hemitórax izquierdo, con catéter continuo que alcanza la vena cava superior. Esqueleto sin lesiones sugerentes de compromiso secundario.
Impresión diagnóstica: Examen sin evidencias de diseminación intra torácica de su enfermedad de base. Leve enfisema pulmonar. Ateromatosis aórtica.